TC de tórax

Descripción de hallazgos:
Vía aérea permeable de calibre conservado. Opacidades focales en vidrio esmerilado en el segmento apical y anterior del lóbulo superior derecho. Atelectasias basales posteriores bilaterales en relación a derrame pleural leve. Aorta de trayecto y calibre conservado. Placas de calcio en la pared aórtica y arterias coronarias. Arteria pulmonar de calibre conservado. Vía venosa en vena cava superior. Corazón normal. Esófago sin alteraciones. Cambios degenerativos de columna dorsal. Pared torácica sin hallazgos.

Impresión diagnóstica:
Pequeños focos en vidrio esmerilado, posiblemente inflamatorios, en el lóbulo superior derecho. Leve derrame pleural bilateral y atelectasia pasiva del lóbulo inferiores. Aterosclerosis aórtica y coronaria.